TC de tórax

Hallazgos:
Árbol traqueo-bronquial principal permeable. No se observan imágenes de condensación. No se observa nódulos pulmonares sospechosos. Superficies pleurales y pericardio sin alteraciones. No se observa derrame pleural. Corazón de tamaño normal. Grandes vasos mediastínicos de trayecto y calibre normales. No se observan linfonodos mediastínicos aumentados de tamaño. Esqueleto torácico sin lesiones traumáticas ni infiltrativas evidentes.

Impresión:
Examen sin hallazgos patológicos.